TC de tórax
Descripción de hallazgos: Vía aérea central permeable. Leve engrosamiento bronquial. No se observan focos de condensación. Tenues opacidades en vidrio esmerilado periféricas bilaterales, de distribución parcheada y que persisten en prono. Se acompañan de pequeños micronódulos centrolobulillares mal delimitados periféricos en ambos lóbulos superiores. Mínimo enfisema paraseptal. Pequeño nódulo adosado a la pleura en el segmento posterior del lóbulo superior derecho de 4 mm. Nódulo de 14 mm sólido en el segmento posterior del lóbulo inferior izquierdo, el cual presenta una gruesa calcificación central, de aspecto benigno. Nódulo sólido en el segmento basal anteromedial de 3 mm en el LII. Nódulo calcificado adyacente al nódulo descrito. Banda de aspecto atelectásico bi basales. Superficies pleural y pericárdica sin alteraciones. Corazón de tamaño normal. Grandes vasos mediastínicos de calibre y trayecto conservados. Escasas placas de ateromas calcificadas aórticas y coronarias. Algunos linfonodos mediastínicos menores a 10 mm. Esqueleto óseo sin lesiones destructivas. Cambios degenerativos de la columna dorso lumbar.
Impresión diagnóstica: Hallazgos compatibles con enfermedad pulmonar intersticial asociada al tabaco. Mínimo enfisema pulmonar. Ateromatosis aórtica y coronaria.